Informe de TC de tórax
Hallazgos: Tráquea y bronquios de calibre normal, permeables. Se han agregado focos parcheados de opacidad en vidrio esmerilado bilaterales de distribución predominante peribroncovascular asociado a leve engrosamiento septal liso, con mayor compromiso de lóbulos superiores. Significativo aumento del derrame pleural izquierdo, actualmente de moderada-severa cuantía, con atelectasia lobar inferior izquierda. No se observa derrame pleural a derecha. Corazón de tamaño normal. Grandes vasos mediastínicos de calibre y trayecto conservados. Catéter venoso subclavio derecho con extremo distal en aurícula derecha. No se identifican linfonodos mediastínicos ni axilares aumentados de tamaño. Resto del estudio sin variación significativa.
Impresión: Se han agregado focos de opacidad en vidrio esmerilado bilaterales, que impresionan de origen congestivo. Parece menos probable por compromiso inflamatorio infeccioso. Progresión del derrame pleural izquierdo y con atelectasia lobar inferior.